Informe de TC de tórax
Hallazgos: Se logra adecuada opacificación de la arteria pulmonar, la cual es de calibre normal a nivel de su tronco principal. No se observa defectos de llene endoluminales sugerentes de trombo. Vasos mediastínicos de configuración habitual. No se observan linfonodos mediastínicos aumentados de tamaño. Corazón de tamaño normal, con relación de ventrículo derecho-ventrículo izquierdo menor a uno. Arbol traqueobronquial principal permeable. Pulmones bien insuflados, no se observan focos de condensación pulmonar ni nódulos. No hay evidencias de derrame pleural ni neumotórax. Pequeños Nódulos hipodensos en el tiroides.
Impresión: Examen negativo para tromboembolismo pulmonar. Nódulos tiroideos, se sugiere evaluar con ultrasonido.